DESCRIPCIÓN DE HALLAZGOS:
Árbol traqueo-bronquial principal permeable. No se observa focos de condensación. Enfisema pulmonar centroacinar en trazas y patrón de atenuación inhomogéneo. Múltiples nódulos en vidrio esmerilado de entre 4 y 7 mm, en ambos campos pulmonares, a modo de ejemplo los de mayor tamaño se ubican en segmento apicoposterior de LSI (imágenes 41, 53 y 94 ), en segmento apical del LSD (imagen de 59), segmento anterior del LSD (imagen 85, 117 y 164), segmento posterior del lóbulo superior derecho (109, 112) y en segmento superior del LID (imagen 140 y 168), Nódulo mixto, con áreas sólidas menores de 2 mm en segmento ápico posterior de lóbulo superior derecho (imagen 114). Superficies pleurales y pericardio sin alteraciones. Corazón de tamaño normal. Calcificaciones en arterias coronarias. Tronco de la arteria pulmonar levemente dilatado, mide 30 mm de diámetro. Resto de vasos mediastínicos de calibre conservado. Calcificaciones vasos supraaórticos, arco aórtico y aorta descendente. Lesión nodular en mediastino anterior, de localización prevascular, que mide aproximadamente 17 x 12 mm y puede corresponder a una adenopatía. Adenopatía paratraqueal inferior derecha 11 mm. En el sexto arco costal izquierdo se observa una lesión ósea cortical, con densidad mixta, de bordes bien definidos, sin interrupción de la superficie ni asociada a masa de partes blandas, de aspecto no agresivo.

IMPRESIÓN:
Múltiples nódulos en vidrio esmerilado bilaterales y nódulo mixto izquierdo, de naturaleza indeterminada. Ateromatosis aortocoronaria y de vasos supraaórticos. Trazas de enfisema pulmonar. Adenopatías mediastínicas.